INFORME DE TC DE TÓRAX

ANTECEDENTES:
Nódulo pulmonar derecho en estudio.

HALLAZGOS:
Tráquea y bronquios permeables. Dilatación bronquial cilíndrica en los lóbulos inferiores Nódulo de 5 mm en el lóbulo superior derecho (imagen 120), inespecífico. Dos pequeños focos de relleno alveolar de ubicación subpleural en el lóbulo inferior derecho. No se observa derrame pleural. Aorta y arteria pulmonar de calibre conservado. Placas de ateroma en la pared aórtica y troncos supraaórticos. No se observan adenopatías hiliares o mediastínicas. Hernia hiatal por deslizamiento. Quiste renal izquierdo. Estructura ósea sin lesiones destructivas o infiltrativas.

IMPRESIÓN:
Bronquiectasias cilíndricas en los lóbulos inferiores. Pequeño nódulo pulmonar derecho y pequeños focos de relleno alveolar en el lóbulo inferior derecho, inespecíficos, que pueden ser de origen inflamatorio o residuales. Hernia hiatal.